Tomografía computada de tórax

Hallazgos:
Árbol traqueo-bronquial principal permeable. No se observa imágenes de condensación ni nódulos sospechosos. Pequeña imagen cistoídea en el lóbulo superior derecho, sin cambios. Superficies pleurales sin alteraciones. Leve cantidad de líquido pericárdico, sin cambios. Corazón de tamaño normal. Grandes vasos mediastínicos de trayecto y calibre normales. No se observa linfonodos mediastínicos aumentados de tamaño. Esqueleto torácico sin lesiones traumáticas ni infiltrativas evidentes. Reservorio de quimioterapia en región pectoral derecha, con extremo distal en vena cava superior, sin cambios. Marcadores metálicos en región mamaria izquierda.

Impresión diagnóstica:
Examen sin evidencia de diseminación intratorácica de primario conocido.